TC DE TÓRAX
DESCRIPCIÓN DE HALLAZGOS: Examen limitado por artefacto de movimiento respiratorio. Vía aérea principal permeable. Secreciones en bronquio fuente derecho. Tubo traqueal en posición baja, a 20 mm de la carina.. Persiste atelectasia parcial de los lóbulos inferiores, de similar cuantía. No se observa focos de condensación.Tampoco derrame pleural significativo. Grandes vasos mediastínicos permeables. Aumento de calibre del tronco de la arteria pulmonar, mide 34 mm. Catéter yugular derecho con extremo distal insinuado en aurícula derecha. Corazón de tamaño normal, no se observa derrame pericárdico. No se observa adenopatías. Sonda enteral avanzada a abdomen. No se observa lesiones óseas destructivas.
IMPRESIÓN: Atelectasia de lóbulos inferiores.